Tomografía computada de tórax
Antecedentes: Obs. TEP, TVP izquierda.
Hallazgos: Adecuado contraste arterial pulmonar en ramas principales. Las ramas distales presentan poco contraste, sin embargo, se observa una imagen hipodensa asociada a dilatación de rama segmentaria distal y subsegmentarias basal anteromedial del LII sugerente de trombo. Tronco arterial pulmonar de calibre conservado, mide 25 mm. Aumento de tamaño del VD, con relación VD/VI mayor de 1. Moderada cantidad de líquido pericárdico. Linfonodos cervicales inferiores derechos, paratraqueales superiores e inferiores derechos e hiliares izquierdos aumentados de tamaño hasta 12 mm a nivel paratraqueal derecho. Aorta de calibre normal. Extenso derrame pleural derecho con densidad líquido. Tráquea y bronquios fuentes permeables. Atelectasia casi completa del LID en relación masa central que se extiende al mediastino y además determina disminución de calibre de las estructuras broncovasculares derechas, especialmente el lóbulo inferior. De línea Focos de relleno alveolar y vidrio esmerilado mal definidos en los lóbulos superiores. Engrosamiento septal bilateral nodular difuso. Algunas nódulos pulmonares en el lóbulo inferior izquierdo hasta 7 mm. Esqueleto torácico sin lesiones destructivas.
Impresión: Signo de tromboembolismo pulmonar segmentario y subsegmentario en LII con signos tomográficos de sobrecarga ventricular derecha. Extenso derrame pleural derecho. Masa central pulmonar derecha de aspecto neoplásico asociada a adenopatías cervicales inferiores, mediastínicas e hiliares y nódulos pulmonares bilaterales. Signos de linfangitis carcinomatosa bilateral. Focos de relleno alveolar y vidrio esmerilado en lóbulos superiores, que pueden estar dados por la progresión de la enfermedad o ser secundario a proceso inflamatorio sobreagregado.